DESCRIPCIÓN DE HALLAZGOS: Examen técnicamente limitado por artefacto de movimiento y adquisición en espiración. Ascenso del hemidiafragma derecho. Árbol traqueo bronquial principal permeable, con engrosamiento difuso de las paredes bronquiales. No se observa imágenes de condensación. Atelectasia parcial del lóbulo inferior izquierdo, del segmento basal posterior y lateral. Enfisema paraseptal leve. Múltiples nódulos pulmonares, los de mayor tamaño ubicados en segmento apical del lóbulo superior derecho, de 10 mm (imagen 81), segmento superior del lóbulo inferior derecho, de 8 mm y 9 mm (imágenes 117 y 150), segmento superior del lóbulo inferior izquierdo, de 18 mm (imagen 121), segmento basal anteromedial del lóbulo inferior izquierdo, de 17 mm (imagen 229), algunos de mayor tamaño y otros no presentes en examen previo. Material de sutura en los lóbulos inferiores. Engrosamiento septal, de contornos lisos, de predominio hacia ambas bases. Leve derrame pleural bilateral, mayor a derecha. No se observa neumotórax. Cardiomegalia, a expensas de las aurículas, con severa dilatación de la aurícula izquierda, de mayor tamaño, respecto a estudio previo. Leve derrame pericárdico. Grandes vasos mediastínicos de calibre y trayecto normal. No se observa linfonodos mediastínicos mayores de 10 mm. Linfonodos mediastínicos derechos calcificados, sin cambios. No se observa lesiones óseas destructivas.
IMPRESIÓN: Nódulos pulmonares bilaterales, compatibles con implantes secundarios, de mayor número y tamaño respecto a estudio previo. Cardiomegalia y signos de congestión pulmonar. Leve derrame pleural bilateral. Leve enfisema pulmonar.